Tomografía computada de tórax

Descripción de hallazgos:
Tráquea y bronquios principales permeables. Opacidades centro lobulillares agrupadas en el segmento anterior del lóbulo superior izquierdo. Banda atelectásica del LSD. Moderado derrame pleural derecho, sin realce de las hojas pleurales ni signos de encapsulamiento, que determina atelectasia pasiva del lóbulo inferior derecho. La aorta torácica es de calibre normal, no presentando engrosamientos parietales que sugieran proceso inflamatorio, tampoco signos de disección ni hematoma mural, calcificación leve del arco aórtico. Arteria pulmonar de calibre normal. Corazón de tamaño conservado. Adenopatía paratraqueal alta derecha, de 11 mm. Vía venosa central derecha con extremo distal en vena cava superior. Los tronco supra aórticos se ven permeables en el segmento visible.

Impresión diagnóstica:
Pequeño foco de bronquiolitis en lóbulo superior izquierdo. Derrame pleural derecho, asociado atelectasia pasiva. Adenopatía mediastinica aislada. No se demostró evidencias de aortitis